TC DE TÓRAX
HALLAZGOS: Tráquea y vía aérea central permeable. Pulmones bien insuflados, con leve enfisema. Pequeños nódulos pulmonares (3) de reciente aparición, de hasta 3 mm, a nivel de LSD, y LID, además se observa aumento de tamaño de un pequeño nódulo en el LII, que actualmente mide hasta 3 mm (antes menor de 2 mm) Pequeño nòdulo cisural izquierdo, de bordes poligonales, que mide hasta 5 mm, sugerente de linfonodo. No hay derrame pleural ni pericárdico. Corazón de tamaño normal, con calcificaciones a nivel dela válvula aórtica con hipertrofia del ventrículo izquierdo, descritos en estudio previo. Calcificaciones parietales a nivel aaórtico y de vasos supraaórticos. Arteria pulmonar de calibre normal, mide hasta 22 mm. Pequeño foco de enostosis en el aspecto basal posterior del cuerpo vertebral de D9.
IMPRESIÓN: Pequeños nódulos pulmonares bilaterales, de reciente aparición a derecha, y con aumento de tamaño a izquierda, sugerentes de implantes secundarios. Algunos signos de leve enfisema. Persisten signos de valvulopatía aórtica. Probable estenosis.